INFORME DE TC DE TÓRAX
HALLAZGOS: Árbol tráqueo-bronquial principal permeable. No se observan imágenes de condensación. Opacidad nodular en vidrio esmerilado de 5 mm en lóbulo medio (imagen 91). Imágenes escasas de enfisema centrolobulillar en lóbulos superiores de predominio a derecha. Pequeña atelectasia basal subsegmentaria izquierda. Superficies pleurales y pericardio sin alteraciones. Corazón impresiona de tamaño normal. Grandes vasos mediastínicos de calibre y trayecto norrmales. Calcificaciones parietales de aorta, arterias coronarias derecha e izquierda (rama descendente anterior y circunfleja), y vasos supraaórticos. Con calcificaciones aórticas se distribuyen en el cayado y aorta descendente. En la aorta ascendente a nivel de la raíz. En la porción tubular no se observan calcificaciones. No se observan linfonodos mediastínicos aumentados de tamaño. Signos de espondilosis dorsal leve.
IMPRESIÓN DIAGNÓSTICA: Aterosclerosis aórtica y coronales según lo descrito. Nódulo pulmonar en vidrio esmerilado el cual se sugiere controlar. Leve enfisema pulmonar.